TC DE TÓRAX

HALLAZGOS:
Vía aérea principal permeable. No se observan focos de condensación ni nódulos pulmonares mayores de 4 mm. No se observa derrame pleural. Grandes vasos mediastínicos permeables y de calibre conservado. Corazón de tamaño normal. Linfonodos mediastínicos de tamaño normal. Esqueleto torácico sin lesiones de aspecto destructivo. IMPRESIN TOMOGRAFICA: Examen sin evidencias de diseminación de enfermedad de base.